Tomografía computada de tórax

Hallazgos:
Examen técnicamente adecuado, con buena opacificación de la arteria pulmonar y sus ramas. No se observan defectos de llene en el árbol arterial pulmonar compatibles con trombos. Tronco de la arteria pulmonar de 35 mm de diámetro. Cámaras cardiacas aumentadas de tamaño, con relación VD/VI > 1. Calcificaciones en el anillo valvular mitral y en arterias coronarias. Grandes vasos mediastínicos de que el trayecto habitual y con calcificaciones parietales aorta. Algunas adenopatías mediastínicas, la de mayor tamaño paratraqueal derecha inferior de 12 mm. Leve derrame pericárdico. No hay derrame pleural significativo. Árbol traqueo-bronquial principal permeable. Leve engrosamiento bronquial. Tenue patrón de atenuación en mosaico bilateral. Leve engrosamiento septal lisos bilateral asociado a pequeñas áreas de vidrio esmerilado peribroncovascular en los segmentos basales posteriores. No observo focos de condensaciones. Nódulo sólido de 10, 6 y 5 mm en el LID (imágenes 194 y 189) Esqueleto torácico sin lesiones infiltrativas evidentes.

Impresión:
Examen sin evidencias de tromboembolismo pulmonar. Signos de hipertensión pulmonar asociada a cardiomegalia. Leve derrame pericárdico. Signos de edema pulmonar intersticial. Patrón de atenuación en mosaico asociado a engrosamiento bronquial, considerar bronquiolitis constrictiva dentro de los diagnosticos diferenciales, correlacionar con antecedentes clínicos. Nódulos pulmonares de naturaleza indeterminada. Ateromatosis aorto-coronaria.